TC de tórax
Descripción de hallazgos: Tráquea y bronquios permeables, de calibre conservado. Parénquima pulmonar de estructura normal, sin focos de condensación ni nódulos mayores de 3 mm. Opacidades hipoventilatorias posteriores bilaterales. Grandes vasos de trayecto y calibre conservado. Corazón de tamaño normal. Pericardio sin alteraciones. Linfonodos hiliares y mediastínicos de tamaño normal. No se identifican lesiones óseas, procesos expansivos o colecciones en la pared torácica.
Impresión: Examen sin hallazgos significativos.